TC de tórax
Descripción de hallazgos: Lupus activo, sospecha de sobreinfección, ¿TBC?, tres meses de tos con expectoración, úlceras durales y lesiones cutáneas Hallazgos. Vía aérea principal permeable. No se observa focos de condensación ni nódulos pulmonares. Atelectasias en banda en el segmento medial del lóbulo medio y língula. Aumento leve difuso de tamaño de la glándula tiroides. Grandes vasos mediastínicos permeables y de calibre normal. Corazón de tamaño normal, no se observa derrame pericárdico. Linfonodos mediastínicos normales. Superficie pleural lisa, no se observa derrame. Sin lesiones óseas de carácter agresivo.
Impresión: Bocio difuso.